TC DE TÓRAX
HALLAZGOS: Adecuado contraste de la arteria pulmonar y sus ramas centrales, menor contraste del lecho distal pulmonar por contextura del paciente. En estas condiciones, no se observa defectos de llenado compatibles con trombos de tipo agudo ni crónico. Tronco arterial pulmonar dilatado, mide 37 mm. Corazón con relación VD/ VI mayor de 1. Mínimo derrame pericárdico. Calcificaciones en arterias coronarias. Aorta de calibre normal, permeable. No se identifica dilatación de arterias bronquiales. No se observa derrame pleural ni adenopatías. Vía aérea principal permeable. No se observa condensaciones ni nódulos pulmonares de carácter sospechoso. Sin lesiones óseas de aspecto agresivo.
IMPRESIÓN: Sin evidencias de tromboembolismo pulmonar. Signos tomográficos de hipertensión pulmonar. Ateromatosis coronaria. Mínimo derrame pericárdico.